Descripción de hallazgos: Vía aérea principal permeable, con escasas secreciones en el lumen de la tráquea. No se observa focos de condensación ni nódulos pulmonares de carácter sospechoso. No se observa derrame pleural. Superficie pleural lisa. Grandes vasos mediastínicos permeables y de calibre normal. Corazón de tamaño normal, sin derrame pericárdico. Linfonodo hiliar derecho de 10 mm, sin cambios desde 2016. No se observa adenopatías mediastínicas ni axilares. Linfonodo calcificado axilar izquierdo. Nódulo tiroideo izquierdo hipodenso de 13 mm. No se observa lesiones óseas traumáticas o destructivas.
Impresión: Sin evidencias de diseminación secundaria. Nódulo tiroideo izquierdo.